Tomografía computada de tórax

Descripción de hallazgos:
Examen limitado por artefacto de movimiento respiratorio y adquisición en espiración. Tráquea y bronquios principales permeables. Se mantienen las bronquiectasias y bronquielectasias sin cambios significativos. Extensos focos de condensación que comprometen prácticamente la totalidad de los lóbulos inferiores, los segmentos posteriores de los lóbulos superiores y lateral del lóbulo medio. Derrame pleural bilateral laminar. No se observa neumotórax. Prácticamente se ha resuelto el derrame pericárdico. El tronco de la arteria pulmonar mide 30 mm. Ateromatosis calcificada de la raíz, arco aórtico y aorta descendente. Linfonodos mediastínicos no presentan cambios. Pequeña hernia hiatal por deslizamiento. Cambios degenerativos de la columna dorsal, caracterizados por espondilosis y nódulos de Schmorl. Sin lesiones óseas infiltrativas. El resto del examen no muestra cambios significativos.